INFORME DE TC DE TÓRAX
DESCRIPCIÓN DE HALLAZGOS: Árbol tráqueo-bronquial principal permeable. Grandes vasos mediastínicos de trayecto y calibre normal. Pulmones bien insuflados, se observa un aumento de densidad en vidrio esmerilado de distribución peribronquial y periférica, en forma bilateral, mayor en los segmentos superiores de ambos lóbulos inferiores y lóbulo medio derecho que ha disminuido en forma significativa respecto a examen previo. Nódulo pulmonar en el segmento superior del lóbulo superior derecho de 11 mm descrito en examen previo, no presenta cambios significativos. Enfisema centrolobulillar, mayor en las regiones superiores de ambos pulmones. No se observa derrame pleural. No se observa linfonodos mediastínicos aumentados de tamaño. Corazón de tamaño normal. Se visualizan lesiones líticas en cuerpos vertebrales y elementos posteriores.
IMPRESIÓN DIAGNÓSTICA: Disminución del compromiso pulmonar. Nódulo pulmonar derecho de aspecto tomográfico indeterminado. Lesiones líticas de cuerpos vertebrales y elementos posteriores concordantes con diagnóstico de referencia.